TC DE TÓRAX
HALLAZGOS: Vía aérea principal permeable con escasas secreciones traqueales. Se ha retirado el tubo traqueal y se ha instalado una cánula de traqueostomía, con su extremo distal a 34 mm de la carina. En el lóbulo superior derecho se identifica resolución de la atelectasia. No se observa aparición de focos de condensación. Moderado derrame pleural bilateral, a derecha de menor cuantía y a izquierda de mayor magnitud, sin signos de loculación. Corazón de tamaño normal, mínimo derrame pericárdico. Aorta y vasos arteriales supraaórticos permeables y de calibre normal, con ateromatosis. Tronco de la arteria pulmonar de 30 mm, sin cambios. Persistencia de defectos de llene compatibles con trombos en rama lingular, sin variaciones. Trombosis aguda-subaguda yugular izquierda, actualmente compromete menos del 50% de su lumen. No se observan linfonodos mayores de 10 mm. No se observa aparición de lesiones óseas de aspecto agresivo. Fractura por aplastamiento de la plataforma superior del cuerpo vertebral T12, sin cambios. Dilatación esofágica. Mínimo edema y enfisema retroesternal en el mediastino superior, posiblemente post traqueostomía. Catéter venoso central izquierdo de inserción periférica con extremo distal en vena cava superior, sin variaciones. Sonda gástrica con extremo distal en el cuerpo, sin cambios. Edema del tejido celular subcutáneo de la pared tóracoabdominal, sin cambios.
IMPRESIÓN: Moderado derrame pleural bilateral. Resolución de la atelectasia del lóbulo superior derecho. Disminución de tamaño del trombo yugular izquierdo. Resto del examen sin cambios significativos.